TOMOGRAFÍA COMPUTADA DE TÓRAX
HALLAZGOS: Árbol tráqueo-bronquial principal permeable. Opacidades en opacidad en vidrio esmerilado bilaterales de distribución periférica y predominio basal. No se observan nódulos mayores a 4 mm. Trazas de enfisema centrilobulillar y leve enfisema paraseptal. Superficies pleurales y pericardio sin alteraciones. No se observa derrame pleural. Corazón de tamaño normal. Grandes vasos mediastínicos de trayecto y calibre normal. Leve ateromatosis del arco aórtico. Adenopatía subcarinal de 13 mm. No se observan lesiones traumáticas ni destructivas del esqueleto torácico. Leve espondilosis dorsal. Hígado de forma y tamaño normales, con disminución difusa de su densidad. Vesícula parcialmente distendida, con un cálculo calcificado en su interior.
IMPRESIÓN DIAGNÓSTICA: Compromiso parenquimatoso pulmonar multifocal compatible con neumopatía COVID-19. Leve enfisema pulmonar. Adenopatía subcarinal, inespecífica. Esteatosis hepática difusa. Colecistolitiasis.